Descripción de hallazgos:
Vía aérea principal permeable. No se observa focos de condensación. Fenómenos atelectásicos en língula y en lóbulos inferiores. Leve engrosamiento del intersticio axial, bilateral y tenues opacidades en vidrio esmerilado centrales pulmonares bilaterales. No se observa neumotórax. Derrame pleural bilateral leve. Grandes vasos mediastínicos de calibre conservado. Corazón globalmente aumentado de tamaño. Leve derrame pericárdico. Algunos linfonodos mediastínicos bilaterales y supraclaviculares menores de 10 mm. Calcificaciones en arterias coronarias. Hernia hiatal por deslizamiento. Leve cantidad de líquido abdominal perihepático.

Impresión diagnóstica:
Algunos signos de edema intersticial pulmonar bilateral. Leve derrame pleural bilateral y leve derrame pericárdico. Cardiomegalia. Ateromatosis cálcica de arterias coronarias. Ascitis leve.